TC de tórax

Hallazgos:
Árbol traqueobronquial principal permeable. Foco de vidrio esmerilado en el segmento posterior del lóbulo superior izquierdo y la língula. Opacidades reticulares subpleurales del aspecto posterior de los lóbulos inferiores asociadas a algunas bronquiolectasias por tracción. No se identifican focos de condensación ni nódulos pulmonares de aspecto sospechoso. Leve enfisema pulmonar centrolobulillar. Superficies pleurales y pericardio sin alteraciones. Corazón de tamaño normal. Ateromatosis aórtica. Grandes vasos mediastínicos de trayecto de calibre normal. No se identifican linfonodos mediastínicos mayores de 10 mm. No se observan lesiones óseas de aspecto agresivo.

Impresión diagnóstica:
Foco de vidrio esmerilado en lóbulo superior izquierdo, que muestra en contexto enferme inflamatoria - Infecciosa, inespecífico. Opacidades reticulares con algunas bronquiolectasias por tracción de los lóbulos inferiores Enfisema pulmonar. Ateromatosis aórtica.